Hallazgos:
Examen con artefacto de movimiento hacia las bases y buena opacificación de la arteria pulmonar y sus ramas. No han aparecido defectos de llene en el árbol arterial pulmonar compatibles con trombos. Dilatación del tronco de la arteria pulmonar hasta 33 mm de diámetro y ateromatosis parcialmente calcificada de la aorta, arteria subclavia derecha y arterias coronarias, sin cambios. Cámaras cardiacas de tamaño conservado, con relación VD/VI < 1. Sin derrame pericárdico. No se observan adenopatías mediastínicas. Vía aérea central permeable. En el parénquima pulmonar han aparecido focos de vidrio esmerilado de predominio periférico en todos los lóbulos pulmonares y un pequeño foco de condensación en língula. Sin derrame pleural ni neumotórax. Esqueleto torácico sin lesiones de aspecto agresivo. Cambios degenerativos de la columna cervical y dorsolumbar. Hernia hiatal sin cambios.

Impresión:
Examen sin evidencias de tromboembolismo pulmonar. Neumonía con patrón altamente sugerente de COVID-19. Resto sin cambios.